Informe de TC de tórax
Hallazgos: La arteria pulmonar alcanza adecuada opacificación en su tronco principal y sus dos ramas principales, no evidenciándose defectos endoluminales, su calibre es normal, rama para segmento anterior de lóbulo superior derecho actualmente permeable. Vasos supra aórticos de configuración habitual. No observo linfonodos mediastínicos aumentados de tamaño. Corazón de tamaño normal, relación ventrículo derecho e izquierdo normal. Árbol traqueo bronquial de calibre normal, permeable. Pulmones adecuadamente expandidos, presentan algunos tractos fibrosos en ambos ápices, no se identifican imágenes de condensaciones ni de nódulos, no se evidencia derrame pleural ni signos de neumotórax.
Impresión: Examen negativo para TEP.